Tomografía computada de tórax

Hallazgos:
Tráquea y bronquios principales permeables. No se observan imágenes de condensación. No se observan nódulos pulmonares sospechosos. Superficies pleurales y pericardio sin alteraciones. Grandes vasos mediastínicos de calibre y trayecto normales. Corazón de tamaño normal. No se observan adenopatías mediastínicas. Esqueleto torácico sin lesiones de aspecto destructivo ni infiltrativo evidentes. Pequeña lesión hepática izquierda de 9 mm en segmento II (9 UH), con el aspecto de un quiste.

Impresión diagnóstica:
Examen sin hallazgos patológicos significativos